Hallazgos: Tubo endotraqueal con extremo distal a 55 mm de la carina. Secreciones endobronquiales a nivel del bronquio fuente Izquierdo. Tapón mucoso endobronquial para el lóbulo inferior izquierdo. Persisten los focos de condensación de los lóbulos inferiores, de similar extensión que en examen previo. Excavación de 14 mm en el foco del lóbulo inferior derecho. Leve disminución de tamaño de nódulos pulmonares situados en el segmento lateral del lóbulo medio y del lóbulo superior izquierdo. El foco de condensación del segmento anterior del lóbulo superior izquierdo se ha cavitado. Leve derrame pleural bilateral. Vasos mediastínicos de calibre conservado. Ateromatosis calcificada aórtica, de troncos supraaórticos y de las arterias coronarias. Corazón de tamaño normal. Leve cantidad de líquido pericárdico, de similar cuantía. No se observan linfonodos mediastínicos mayores de 10 mm. Catéter yugular derecho con extremo distal en vena cava superior. Sonda enteral avanzada a abdomen.
Impresión: Extensos focos de condensación en lóbulos inferiores, a derecha con pequeña cavitación. También se cavitado un foco del lóbulo superior izquierdo. Tapón mucoso en bronquio lobar inferior izquierdo. Leve derrame pleural bilateral. Resto del examen sin cambios significativos.